Informe de TC de tórax
Hallazgos: Vía aérea principal permeable. No se observa focos de condensación. Tenues opacidades en vidrio esmerilado en los segmentos apical y posterior del lóbulo superior derecho y superior del lóbulo inferior derecho. No se observa nódulos pulmonares sospechosos ni derrame pleural. Grandes vasos mediastínicos permeables y de calibre normal. Placas de ateroma de predominio hipodenso aórticas, en el arco de superficie irregular. Corazón de tamaño normal. Linfonodos mediastínicos de tamaño normal. Linfonodos hiliares de 5 mm. Algunos linfonodos axilares de morfología normal. Esqueleto torácico sin lesiones destructivas.
Impresión diagnóstica: Tenue vidrio esmerilado pulmonar derecho, que puede ser de origen inflamatorio. Ateromatosis aórtica.